Tomografía computada de tórax

Hallazgos:
Examen técnicamente adecuado, con buena opacificación de la arteria pulmonar y sus ramas. No se observan defectos de llene en el árbol arterial pulmonar compatibles con trombos. Tronco de la arteria pulmonar de 18 mm de diámetro. Relación VD/VI < 1. Ambos valores en rango normal. Grandes vasos mediastínicos sin alteraciones. Corazón de tamaño normal. No se observa derrame pericárdico. Linfonodos mediastínicos de tamaño conservado. No se observa derrame pleural. Árbol traqueo-bronquial principal permeable. Foco de condensación periférico de base pleural en el aspecto anterior del segmento medial del lóbulo medio. Fenómenos hipoventilatorios en ambas bases pulmonares. Esqueleto torácico sin alteraciones significativas.

Impresión diagnóstica:
Examen sin evidencias de tromboembolismo pulmonar. Foco de condensación periférica en el lóbulo medio.